Hallazgos:
Volúmenes pulmonares conservados. No se observan signos de enfermedad pulmonar intersticial ni de ocupación del espacio alveolar. No se observa signos de fibrosis. El árbol traqueobronquial principal se observa permeable. Las estructuras vasculares mediastínicas no presentan alteraciones. No se observa linfonodos mediastínicos aumentados de tamaño. Cámaras cardiacas de tamaño normal. Calcificaciones en arterias coronarias. Electrodos marcapasos en aurícula derecha y ventrículo derecho. Nódulo de 3 mm de diámetro en el segmento basal lateral del lóbulo inferior derecho. Nódulo de 4 mm de diámetro en el segmento lingular superior. Nodulo de 4 mm en el segmento basal posterior del lobulo inferior izquierdo.